Informe de TC de tórax

Hallazgos:
Adecuado contraste de la arteria pulmonar y sus ramas. Dilatación y defectos de llenado en las ramas para el lóbulo superior e inferior derechos, con extensión ramas segmentarias y subsegmentarias, compatibles con trombos. Otros defectos de llenado más pequeños segmentarios en el LSI. Tronco arterial pulmonar de calibre normal, mide 27 mm. Corazón de tamaño normal, leve cantidad de líquido pericárdico. Aorta torácica permeable y de calibre normal. No se observaron adenopatías ni derrame pleural. Pequeña hernia hiatal por deslizamiento. Vía aérea principal permeable. Leve dilatación bronquial cilíndrica bibasal. No se observaron focos de condensación ni nódulos de carácter sospechoso. Bandas atelectásicas bibasales. Nódulo pulmonar calcificado en la língula, benigno. Fracturas con signos de consolidación en evolución del noveno arco anterior derecho y del octavo anterior izquierdo. Otras secuelas de fracturas costales anteriores derechas. No se observa lesiones óseas de carácter agresivo Sin lesiones óseas de carácter agresivo. Diverticulosis de colon, sin signos de complicación. Calcificaciones de los senos renales.

Impresión diagnóstica:
Tromboembolismo pulmonar lobar y segmentario bilateral, sin signos de sobrecarga ventricular derecha. Leve derrame pericárdico. Hernia hiatal.